Informe de TC de tórax
Descripción de hallazgos: Vía aérea principal permeable. No se observa imágenes de condensación. Algunos nódulos pulmonares calcificados, benignos. Grandes vasos mediastínicos de calibre conservado, con algunas placas de ateromas parcialmente calcificadas parietales en el arco aortico y troncos supraaórticos. Corazón de tamaño normal. Mínima cantidad de líquido pericárdico. Linfonodos mediastínicos menores de 10 mm e hiliares bilaterales de hasta 6 mm, algunos de ellos parcialmente calcificados.
Impresión diagnóstica: Ateromatosis cálcica aórtica y de troncos supraaórticos. Examen sin variaciones significativas respecto a estudio previo.